TC de tórax
Descripción de hallazgos: Examen con artefacto de movimiento. Árbol traqueo-bronquial principal permeable. No se observa imágenes de condensación ni nódulos. Tenues opacidades en aspecto posterior de ambos campos pulmonares posiblemente fenómenos hipoventilatorios por decúbito. Atelectasias subsegmentarias bibasales. No se observa derrame pleural. pericardio sin alteraciones. Corazón de tamaño normal. Grandes vasos mediastínicos de trayecto conservado. Tronco de la arteria pulmonar mide 31 mm, sin cambios significativos. Calcificaciones parietales parcialmente calcificadas en el tronco aórtico, vasos supraaórticos y arterias coronaria. Linfonodos mediastínicos de hasta 10 mm. Linfonodo hiliar derecho de 13 mm sin cambios significativos. Persiste imagen erosiva, con algunos elementos escleróticos del cuerpo vertebral T12 y L1. En las imágenes del abdomen superior persiste aerobilia, de predominio izquierdo.
Impresión diagnóstica: Algunos linfonodos mediastínicos e hiliares, sin cambios significativos con estudio previo. Leve dilatación del tronco de la arteria pulmonar, sin cambios.